TC DE TÓRAX
HALLAZGOS: Se obtiene adecuada opacificación de la arteria pulmonar y sus ramas. Tronco de la arteria pulmonar de calibre normal (2.2 cm). No se observan imágenes endoluminales sugerentes de trombo. Arbol traqueobronquial principal permeable. No se observan nódulos pulmonares ni focos de condensación. No se observa derrame pleural. No se observan linfonodos mediastínicos mayores a 10 mm. Corazón de tamaño normal. No observo derrame pericárdico. Grandes vasos de morfología habitual.
IMPRESIÓN DIAGNÓSTICA: Examen negativo para tromboembolismo pulmonar. Resto del examen sin hallazgos significativos.